Informe de TC de tórax

Hallazgos:
Vía aérea central permeable, con algunas secreciones en el bronquio fuente derecho. Tubo traqueal con extremo a 41 mm de la carina. Sobredistensión del cuff del tubo. Marcada alteración de la arquitectura del parénquima pulmonar, caracterizada por extenso enfisema centrolobulillar y paraseptal. Bulas bilaterales, la mayor en lóbulo inferior izquierdo de 59 x 46 mm. Atelectasias cicatriciales de lóbulos superiores, mayor a izquierda, sin cambios significativos. Persisten pequeños focos de relleno alveolar bilaterales, destacando una imagen nodular alargada de 19 mm en el lóbulo superior izquierdo, que no presenta cambios significativos. Leve derrame pleural bilateral. Corazón de tamaño normal. Sonda de marcapaso con extremo distal en ventrículo derecho. Grandes vasos mediastínicos de trayecto y calibre normales, el tronco de la arteria pulmonar, mide 27 mm y la aorta ascendente mide 35 mm. Calcificaciones parietales de la aorta y arterias coronarias. No se observa linfonodos mediastínicos mayores de 10 mm. Esqueleto torácico sin lesiones destructivas. Aumento de tamaño de la tiroides. Catéter central derecho con extremo en vena cava superior. Sonda enteral con extremo distal en estomago.-

Impresión:
Leve derrame pleural bilateral. Enfisema pulmonar. Cambios cicatriciales de lóbulos superiores. Arterioesclerosis aórtica y coronaria. Bocio.